Tomografía computada de tórax
Hallazgos: Tráquea y bronquios principales permeables. Engrosamiento difuso de las paredes bronquiales especialmente hacia lóbulos inferiores. Moderada cantidad de secreciones adosadas a la pared de la tráquea distal y bronquio derecho. Enfisema pulmonar moderado, heterogéneo, de predominio pan lobular y en lóbulos superiores. En el LII hay opacidad periférica mal delimitada, en contacto con la pleura, de límites espiculados, que mide 15 mm (imagen 117). Pequeñas opacidades centrolobulillares en ambos lóbulos inferiores. Atelectasia subsegmentaria basal derecha. Aorta, arteria pulmonar de calibre normales, corazón de tamaño conservados, calcificación parcial del anillo mitral. Finas calcificaciones en válvula aórtica. No se demostró derrame pleural ni pericárdico.
Impresión: Moderada enfisema pulmonar, cambios inflamatorios difusos de la vía aérea. Opacidad parenquimatosa periférica en LII, que podría ser de origen inflamatorio sin embargo se sugiere controlar. Focos de bronquiolitis en ambos lóbulos inferiores. Ateromatosis aortocoronaria.